Tomografía computada de tórax

Hallazgos:
Arteria pulmonar a nivel de la bifurcación de calibre normal mide 24 mm. No se observan defectos de llene sugerentes de trombos. Cámaras cardiacas de tamaño normal, sin desviación de septo y con relación VD/VI menor a 1. No se observa derrame pericardico. Calcificaciones de arterias coronarias. Grandes vasos mediastínicos de trayecto y calibre normal. Aorta permeable, sin signos de disección, aorta ascendente 34 mm, aorta descendente mide 23 mm. Se observan placas ateromatosas aorticas principalmente en origen de arteria mesentérica superior y de tronco celiaco, esta última presenta una estenosis significativa sobre un 70% con una longitud estimada de 20 mm, logrando adecuada permeabilidad distal a través de colaterales. Árbol tráqueo-bronquial principal permeable. Pulmones bien insuflados, se observan imagines de bronquiectasias en segmento medio y segmentos basales de lóbulos inferiores, con leves signos de enfisema centrolobulillar y paraseptal. Nódulos pulmonares de 2mm en segmento posterior de LSD, de 4 mm en segmento superior de LID y de 2 mm en basal anterior de LID. Nódulos de 2 mm basal anterior de LII, 4 mm en basal posterior de LII, 3 mm en la lingula, segmento apicalposterior de LSI y un nódulo adosado a cisura mayor izquierda de 6 mm. No se observa derrame pleural. No se observan linfonodos mediastínicos aumentados de tamaño. Un linfonodo calcificado de 7 mm subcarinal y paraesofágico de 10 mm. Se observa hernia de Bochdalek derecha. Quiste simple de 15 mm renal derecho. Divertículos de colon descendente sin signos de complicación actual.

Impresión diagnóstica:
Examen negativo para disección aortica. Ateromatosis calcica de la aorta, con compromiso del origen de arteria mesentérica superior y tronco celiaco, este último con estenosis significativa. Nódulos pulmonares bilaterales de naturaleza indeterminada. Bronquiectasias en los segmentos descritos. Diverticulosis sin signos de complicación actual. Quiste renal derecho simple. Hernia de Bochdalek.